Informe de TC de tórax

Hallazgos:
Se logra adecuado contraste a nivel de arteria pulmonar y ramas segmentarias. No se observan defectos de llenado sugerentes de trombos. Arteria pulmonar a nivel de la bifurcación de calibre normal. El tronco de la arteria pulmonar mide 31 mm. Medidas de la aorta: - Anillo valvular 24 mm - Región sinusal: 36 mm - Union sinotubular: 23 mm - Aorta ascendente: 36 mm - Aorta descendente: 25 mm Placas de ateromas parietales calcificadas a nivel del arco, aorta descendente y ambas arterias iliacas comunes. Troncos supraaórticos permeables y de calibre normal. Cámaras cardiacas de tamaño normal, sin desviación de septo y con relación VD/VI menor a 1. Árbol tráqueo-bronquial principal permeable. Grandes vasos mediastínicos de trayecto y calibre normal. Pulmones bien insuflados, sin imágenes de condensación. No se observa derrame pleural. No se observa linfonodos mediastínicos aumentados de tamaño.

Impresión diagnóstica:
Examen negativo para tromboembolismo pulmonar. Aumento de calibre del tronco de la arteria pulmonar. Ateromatosis aortoilíaca.